Tomografía computada de tórax

Descripción de hallazgos:
Árbol traqueo-bronquial principal permeable. Pulmones sin focos de condensación ni nódulos sospechosos. Superficies pleurales y pericardio sin alteraciones. Corazón de tamaño normal. Calcificaciones en arterias coronarias. Grandes vasos mediastínicos de trayecto y calibre normales. No observo linfonodos mediastínicos aumentados de tamaño. Pequeñas adenopatías axilares izquierdas de 14 mm. Esqueleto torácico sin lesiones de aspecto agresivo.

Impresión diagnóstica:
Adenopatías axilares izquierdas, inespecíficas. Ateromatosis coronaria.